TC DE TÓRAX
HALLAZGOS: Examen parcialmente limitado por artefacto de movimiento. Árbol traqueo bronquial principal permeable. Desplazamiento de la tráquea superior a derecha por elongación de vasos. Pulmones hipoinsuflados. Atelectasias subsegmentarias en lóbulos inferiores. Opacidades en vidrio esmerilado y engrosamiento septal en ambos lóbulos superiores dando aspecto de empedrado, en ambos lóbulos superiores, de distribución periférica y peribroncovascular. Estos hallazgos son de mayor extensión en LSD, donde además se asocia a pequeños focos de condensación. Superficies pleurales sin alteraciones. Leve dilatación de AI. Extensa ateromatosis coronaria y calcificaciones en plano valvular aórtico. Discreto derrame pericárdico. Tronco arterial pulmonar de 31 mm. Resto de grandes vasos mediastínicos de calibre y trayecto normales. Ateromatosis en aorta y troncos supra aórticos. No se observa adenopatías mediastínicas. Pequeña hernia hiatal. Fracturas por aplastamiento de cuerpos vertebrales T6 a T8 y L1, esta última con leve desplazamiento del muro posterior hacia el canal medular.
IMPRESIÓN: Hallazgos pulmonares sugerentes de neumonía por COVID-19. Leve dilatación del tronco arteria pulmonar y la AI. Ateromatosis aotocoronaria y supraaórtica. Degeneración esclerótica valvular aórtica. Fracturas por insuficiencia de cuerpos vertebrales T6 - T8 y L1.